Informe de TC de tórax

Hallazgos:
Árbol tráqueo-bronquial principal permeable. No se observa focos de condensación. Los dos pequeños nódulos pulmonares del lóbulo medio y del lóbulo superior izquierdo (imágenes 76 y 93) no han variado de tamaño. No han aparecido nuevos nódulos pulmonares. No se observa engrosamiento ni derrame pleural. Corazón de tamaño normal. No se observa derrame pericárdico. Grandes vasos mediastínicos de trayecto y calibre conservado. Ateromatosis aorto-coronaria calcificada. No se observa linfonodos mediastínicos ni hiliares aumentados de tamaño. El esqueleto torácico no presenta lesiones óseas traumáticas ni destructivas.

Impresión diagnóstica:
Pequeños nódulos pulmonares bilaterales sin variaciones.